Tomografía computada de tórax

Hallazgos:
Examen limitado por artefactos de movimiento. Se logra una adecuada opacificación de la arteria pulmonar y sus ramas. Tronco de arteria pulmonar de calibre normal (2,8 cm.) No se observan imágenes endoluminales sugerentes de trombo. Corazón aumentado de tamaño fundamentalmente a expensas de ambas aurículas. Como variante anatómica se observa arteria carótida izquierda que nace del tronco braquio cefálico. No se observa derrame pericárdico. Condensación periférica del segmento posterior del lóbulo inferior derecho y atelectasia de los segmentos basales posterior y lateral del lóbulo inferior izquierdo, asociado a leve derrame pleural bilateral mayor a izquierda. Electrodo de desfibrilación ubicado en el ápex del ventrículo derecho.

Impresión:
Examen negativo para TEP. Cardiomegalia. Derrame pleural bilateral leve, mayor a izquierda Atelectasia de segmentos basales del lobulo inferior izquierdo, secundario a derrame pleural. Foco de condensación del segmento basal posterior del lobulo inferior derecho.